TC DE TÓRAX

HALLAZGOS:
Arbol traqueo-bronquial principal permeable. Persisten nódulos pulmonares centrolobulillares en árbol en brote distribuidos en ambos campos con predominio en las bases, asociado a pequeñas condensaciones peribronquiales en segmentos basales de los LI, e impactacion mucosa bronquial en LII, sugerentes de bronquiolitis de patrón hipersecretor, dichas alteraciones son mas extensas que en estudio previo. Superficies pleurales y pericardio sin alteraciones. Corazón de tamaño normal. Linfonodos cervicales, mediastínicos, axilares de similar tamaño que el descrito en examen previo. Grandes vasos mediastínicos de trayecto y calibre normal. Esqueleto torácico sin lesiones. El resto del examen sin cambios significativos que consignar.

IMPRESIÓN DIAGNÓSTICA:
Alteración pulmonar multifocal de aspecto inflamatorio-infeccioso, con leve mayor extensión que en TC previa.